TC de tórax

Descripción de hallazgos:
Árbol traqueo bronquial principal permeable. Condensación y atelectasia parcial del lóbulo inferior izquierdo, asociado a calcificaciones parenquimatosas periféricas. Pequeña condensación y atelectasia del segmento posterior del lóbulo inferior derecho, también asociado a calcificaciones del parénquima a este nivel. Derrame pleural bilateral de mayor cuantía a izquierda. Ascenso del hemidiafragma izquierdo. La aorta ascendente mide 30 mm. Placaa de ateroma calcificadas en arco y aorta descendente. El tronco de la arteria pulmonar mide 23 mm. Corazón de tamaño normal. No se observa derrame pericárdico. Linfonodos paracardiacos y de la cadena mamaria derecha aumentados de tamaño, Nódulo de mama derecha del cuadrante inferoexterno.

Impresión:
Condensación y fenómenos atelectásicos del lóbulo inferior izquierdo, asociado a calcificaciones distróficas. Leve derrame pleural bilateral, de mayor a izquierda. Adenopatías paracardiacas y de la cadena mamaria derecha Ascenso del hemidiafragma izquierdo. Nódulo mama derecha